Tomografía computada de tórax

Hallazgos:
Artefacto por movimiento respiratorio. Buena opacificación de la arteria pulmonar y sus ramas. No se observan defectos de llene en el árbol arterial pulmonar compatibles con trombos. Tronco de la arteria pulmonar de 22 mm de diámetro. Cámaras cardiacas de tamaño conservado, con relación VD/VI < 1. Restantes vasos mediastínicos de trayecto y calibre normales. No se observan imágenes de condensación. Nódulos pulmonares bilaterales conocidos sin cambios. No han aparecido nuevos nódulos. Derrame pleural bilateral de mayor cuantía respecto a examen previo, asociado a atelectasias bibasales. Resto del examen no muestra cambios relevantes para mencionar.

Impresión:
Examen sin evidencias de tromboembolismo pulmonar. Derrame pleural bilateral de mayor cuantía asociado a atelectasias bibasales. Nódulos nodulares pulmonares bilaterales sugerentes de implantes secundarios, sin cambios.